TC de tórax
Hallazgos: Tráquea y bronquios principales permeables. No se identifican imágenes de condensación ni nódulos pulmonares sospechosos. Trazas de enfisema centroacinar. Superficies pleurales sin alteraciones. Pericardio fino, sin derrame. Válvula aórtica de morfología bicúspide, con leve calcificación en sus velos y dilatación de la raíz. Aorta ascendente dilatada, con un calibre máximo de 47 mm en segmento distal. El arco proximal también presenta leve dilatación, mide hasta 33 mm. Restantes segmentos de la aorta torácica de calibre conservado. Finas placas ateromatosas calcificadas en segmento ascendente y en el arco. Corazón de tamaño normal. Calcificaciones en vasos coronarios. Tronco de la arteria pulmonar de calibre normal. No se identifican adenopatías mediastínicas. Esqueleto torácico sin lesiones agresivas evidentes.
Impresión: Aorta bicúspide con dilatación de la raíz y aorta ascendente. Ateromatosis aórtica y de vasos coronarios.